Hallazgos: Imágenes de enfisema y fibrosis pulmonar no presentan cambios al comparar con estudio previo. El nódulo pulmonar de 12 mm ubicado en la língula no presenta cambios de morfología ni tamaño. No se han agregado otros nódulos ni focos de condensación. Superficies pleurales normales. Placas de ateroma calcificadas en la pared aórtica y en arterias coronarias. La aorta ascendente mide 40 mm y la descendente 38 mm. El tronco de la arteria pulmonar principal mide 31 mm. Corazón de tamaño normal. Leve engrosamiento pericárdico. Linfonodos mediastínicos prominentes, sin embargo menores de 10 mm.
Impresión: Enfisema y fibrosis pulmonar sin cambios significativos. Nódulo pulmonar lingular sin variaciones. Leve aumento de calibre del tronco de la arteria pulmonar. Leve aumento de calibre de la aorta ascendente. Aterosclerosis aórtica y coronaria.